Tomografía computada de tórax

Hallazgos:
Vía aérea principal permeable. Impactaciones mucosas en la vía aérea periférica de los lóbulos inferiores. Engrosamiento difuso de las paredes bronquiales. Foco de condensación nodular de 35 mm en el segmento basal posterior del lóbulo inferior izquierdo, que no está descrito en informes anteriores. Otro pequeño foco de condensación subpleural aplanado en el segmento anterior del lóbulo superior derecho. Opacidades en banda en los lóbulos superiores asociadas a vidrio esmerilado, distribuidas en los segmentos posteriores y paramediastínicas. Enfisema pulmonar paraseptal sustancial y centrolobulillar leve. Derrame pleural laminar izquierdo. Grandes vasos mediastínicos permeables, el tronco pulmonar mide 31 mm. Placas de ateroma parietales calcificadas aórticas. Corazón de tamaño conservado. Calcificaciones coronarias, no se observa derrame pericárdico. Hernia hiatal por deslizamiento. Tiroides aumentada de tamaño, con pequeños nódulos hipodensos. Adenopatía paratraqueal inferior izquierda de 15 mm. Sin lesiones óseas de carácter agresivo. Cambios degenerativos acentuados en columna vertebral. Nódulo sólido suprarrenal izquierdo de 26 mm, descrito en examen anterior. Dilatación de la vía biliar intra y extrahepática. Quistes renales bilaterales.

Impresión diagnóstica:
Condensación nodular del lóbulo inferior izquierdo, que pudiera ser de origen inflamatorio. Se sugiere controlar en 6-8 semanas. Bandas parenquimatosas y vidrio esmerilado en lóbulos superiores, pudieran ser residuales de proceso inflamatorio en evolución. Enfisema pulmonar. Derrame pleural laminar izquierdo. Ateromatosis aortocoronaria. Leve dilatación de la arteria pulmonar. Adenopatía mediastínica izquierda. Hernia hiatal. Bocio nodular. Nódulo suprarrenal izquierdo.